TOMOGRAFÍA COMPUTADA DE TÓRAX
HALLAZGOS: Tráquea y bronquios principales permeables y de calibre conservado. En la base del pulmón derecho persisten dos opacidades nodulares de 7 mm., subpleurales que no presentan cambios al comparar con estudio anterior. No se observan otras opacidades nodulares. Superficies pleurales normales. Grandes vasos de configuración y calibre conservado. No se observa linfonodos hiliares o mediastínicos aumentados de tamaño. En los cortes abdominales se visualiza un hemangioma de 9 cm. en el lóbulo derecho y adyacente a este, un hemangioma de 1.3 cm. Nódulos tiroídeos bilaterales.
IMPRESIÓN DIAGNÓSTICA: Opacidades nodulares basales derechas sin cambios al comparar con estudio anterior. Nódulos tiroídeos. Hemangiomas hepáticos.